TC DE TÓRAX

DESCRIPCIÓN DE HALLAZGOS:
Árbol tráqueo-bronquial principal permeable. Grandes vasos mediastínicos de trayecto y calibre normales. Pulmones bien insuflados, sin sombras de condensación. Nódulo de 3 mm en segmento anterior de LSI.. Nódulo de 4 mm en el segmento basal lateral del LID. No se observa derrame pleural. Linfonodos paracardiacos aumentados de tamaño (el mayor de 15 mm). Corazón de tamaño normal.

IMPRESIÓN DIAGNÓSTICA:
Nodulos pulmonares de naturaleza indeterminada. Adenopatías mediastínicas paracardíacas.